Informe de TC de tórax

Hallazgos:
Árbol tráqueo-bronquial principal permeable. Grandes vasos mediastínicos de trayecto y calibre normal. Pulmones bien insuflados, sin sombras de condensación 2 nódulos pulmonares de 3,3 mm en segmento apicoposterior del LSI. Nódulo pulmonar de 2,7 mm en segmento apical del LSD No se observa derrame pleural. No se observa linfonodos mediastínicos aumentados de tamaño. Corazón de tamaño normal. Calcificaciones parietales aorticas Columna dorsal sin hallazgos patológicos